Informe de TC de tórax

Hallazgos:
Árbol traqueo bronquial permeable. No observo signos de condensación. Nódulo en vidrio esmerilado en el segmento basal posterior del lóbulo inferior izquierdo de 9 mm de diámetro mayor, sin cambios con respecto a exámenes previos. Superficies pleurales y pericardio sin alteraciones. Corazón de tamaño normal. Grandes vasos mediastínicos de trayecto y calibre normales. No se observa linfonodos mediastínicos aumentados de tamaño. Esqueleto torácico sin lesiones traumáticas ni infiltrativas evidentes.

Impresión diagnóstica:
Nódulo subsólido persistente en el segmento basal posterior izquierdo, por lo que constituye nódulo sospechoso.